HALLAZGOS: La traquea se observa dilatada, mide 2,4 cm. de diámetro. Dilatación bronquial de ambos pulmonares, principalmente en lóbulos superiores, en especial en las regiones apicales donde se asocian a ocupación del espacio aéreo de ubicación periférica. También se observan algunas bronquiectasias prominentes en el lóbulo inferior derecho. A las bronquiectasias descritas se superpone un compromiso de aspecto reticular caracterizado por opacidades lineales, algunas áreas de aumento de densidad en vidrio esmerilado, retículo intralobulillar y bronquiectasias por tracción. Hay escasos focos de ocupación del espacio aéreo de ubicación periférica excepto los descritos en las regiones apicales. No observo áreas de atrapamiento aéreo ni nódulos pulmonares. Superficies pleurales normales. Grandes vasos de calibre normal. Ateromatosis aórtica. Corazón de tamaño normal. Linfonodos hiliares y mediastínicos sin alteración.
IMPRESIÓN: Leve dilatación de la traquea. Bronquiectasias bilaterales asociado a signos de enfermedad pulmonar intersticial con hallazgos de fibrosis.